Tomografía computada de tórax
Hallazgos: Los pequeños nódulos pulmonares ubicados en el segmento superior del lóbulo inferior izquierdo de 2 mm. y el nódulo de la língula de 3,5 mm. no presentan variación. Se observa otro nódulo que también se ubica en la língula que previamente media 3 mm. y actualmente mide 4 mm. El nódulo de 6 mm. descrito en el lóbulo inferior izquierdo actualmente no se observa. Con reconstrucciones MIP se logran definir 2 pequeños nódulos en el lado derecho, uno perihiliar y otro en el segmento posterior del lóbulo superior de 3 y 2 mm. respectivamente, sin cambios al comparar con estudios previos. No se observan otros nódulos, focos de condensación ni signos de compromiso intersticial. Superficies pleurales normales. Grandes vasos de calibre y configuración normal. Corazón de tamaño conservado. No se observan linfonodos hiliares o mediastínicos aumentados de tamaño.
Impresión diagnóstica: Control nódulos pulmonares. El nódulo del segmento anteromedial del lóbulo inferior izquierdo ya no se observa. Leve aumento de tamaño de un nódulo ubicado en la língula. El resto de los nódulos pulmonares visualizados en estudios previos no presentan variaciones.